Informe de TC de tórax
Hallazgos: Sospecha de síndrome aórtico agudo. Hallazgos. Aorta torácica permeable y de calibre normal en todos sus segmentos, no se observa flap de disección ni hematoma parietal, tampoco cambios inflamatorios perivasculares. Presenta algunas placas de ateroma no calcificadas parietales en la porción descendente. Troncos supraaórticos, tronco celíaco, arteria mesentérica superior y arterias renales permeables en el origen, sin estenosis significativas. Dilatación de arterias bronquiales bilaterales hasta 3 mm. Tronco arterial pulmonar de calibre normal, permeable, sus ramas centrales están algo dilatadas. Corazón con dilatación de las aurículas, no se observa derrame pericárdico. Calcificaciones en arterias coronarias. No se observa adenopatías ni derrame pleural. Vía aérea principal permeable, con secreciones en el lumen de la tráquea. Leve dilatación bronquial cilíndrica en los lóbulos inferiores, algo mayor a izquierda. No se observa focos de condensación. Algunas bandas parenquimatosas en la língula y en la periferia de los segmentos basales anteromedial del lóbulo inferior izquierdo y posterior del lóbulo inferior derecho. Nódulos calcificados pulmonares bilaterales, benignos. No se observa nódulos de carácter sospechoso ni lesiones óseas de aspecto agresivo. Bocio leve. Pequeñas calcificaciones esplénicas.
Impresión: Leve dilatación de arterias bronquiales. Ateromatosis aortocoronaria. Dilatación biauricular.